TC DE TÓRAX

ANTECEDENTES:
Lupus. Dolor torácico.

DESCRIPCIÓN DE HALLAZGOS:
Tráquea y bronquios permeables, de calibre conservado. Parénquima pulmonar sin focos de condensación ni nódulos sospechosos. Banda atelectásicas subsegmentarias bibasales. No se observa derrame pleural. Grandes vasos del mediastino de trayecto y calibre conservado. Corazón de tamaño normal. No se observan linfonodos hiliares o mediastínicos aumentados de tamaño. Leve cantidad de líquido pericárdico, en rango fisiológico. No se identifican lesiones óseas. Glándula tiroides disminuida de volumen. Esteatosis hepática.

IMPRESIÓN:
Banda atelectásica subsegmentarias basales.